Informe de TC de tórax
Hallazgos: Aorta de trayecto y calibre normales, no se observa flap de disección. Se obtiene adecuado opacificación a nivel de arteria pulmonar y de sus ramas. No se identifican defecto de llene endoluminal en arteria pulmonar ni en sus ramas compatibles con trombos. El diámetro de la arteria pulmonar es de calibre normal, mide 20 mm. La relación entre el diámetro del ventrículo derecho y el diámetro del ventrículo izquierdo es menor a 1, tampoco se ve desviación del tabique interventricular hacia la izquierda. Cavidades cardíacas de características habituales. No observo linfonodos mediastinicos aumentados de tamaño. Tráquea y bronquios principales permeables. Pulmones bien insuflados, sin sombras de condensación ni nódulos. No se observa derrame pleural. No se observa linfonodos mediastínicos aumentados de tamaño. Corazón de tamaño normal. Nódulo hipodenso de 17 x 12 mm en lóbulo tiroideo derecho.
Impresión diagnóstica: Examen negativo para disección aortica. Nódulo tiroideo. .